TOMOGRAFÍA COMPUTADA DE TÓRAX
HALLAZGOS: Moderado hdroneumotórax derecho loculado. El derrame pleural se introduce en la cisura menor y en la cisura mayor y se observan evidencias de loculación también en estas ubicaciones. La pleura se visualiza moderadamente engrosada. Condensación y atelectasia del lóbulo medio y lóbulo inferior derecho prácticamente completa. No se observan imágenes de cavitación, necrosis ni bulas pulmonares. Engrosamiento septal en el lóbulo superior derecho probablemente secundario a el derrame. En el pulmón izquierdo se observa atelectasia cicatricial del segmento anterior del lóbulo superior izquierdo asociado a bronquiectasia. Se observa una bula de 2 cm. a este nivel. El lóbulo inferior izquierdo se aprecia disminuido de volumen con bronquiectasias cilíndricas y quísticas. Pequeña condensación subpleural en el segmento lateral. Leve derrame pleural izquierdo. Grandes vasos de configuración y calibre conservado. Corazón de tamaño normal. Linfonodos hiliares derechos y mediastínicos aumentados de tamaño de hasta 1,2 cm., más probablemente reactivos. Luego del uso de contraste endovenoso se observan homogéneos. Glándulas suprarrenales normales. Enfermedad degenerativa de columna dorsal.
IMPRESIÓN DIAGNÓSTICA: Hidroneumotórax derecho loculado. Condensación y atelectasia del lóbulo medio e inferior derecho. Bronquiectasias en el pulmón izquierdo quísticas y varicosas. Leve derrame pleural izquierdo. Adenopatías mediastínicas más probablemente reactivas.